TOMOGRAFÍA COMPUTADA DE TÓRAX
ANTECEDENTES CLÍNICOS: Obs Edema pulmonar.
DESCRIPCIÓN DE HALLAZGOS: Tubo traqueal a la altura de la carina. Engrosamiento bronquial de predominio central bilateral. Moderado derrame pleural bilateral sin signos de tabicación. Atelectasia en ambos lóbulos inferiores en relación al derrame. No se observan focos de condensación. Aumento atenuación en vidrio esmerilado de predominio en las regiones superiores. Aorta torácica de trayecto y calibre conservado. Aumento de calibre del tronco de la arteria pulmonar mide 35 mm. Calcificaciones en arterias coronarias. Corazón aumentado de tamaño a expensas de las cavidades derechas. Calcificaciones en el anillo de la válvula mitral. Dilatación de la vena cava superior e inferior. Vía venosa insinuada en aurícula derecha. Derrame pericárdico leve. Sonda esofágica con loop en la región distal y que asciende hasta el tercio superior del tórax. Signos de daño hepático crónico. Moderada cantidad líquido libre intraabdominal. Edema de la pared torácica. No se observan lesiones óseas destructivas o infiltrativas.
IMPRESIÓN DIAGNÓSTICA: Cardiomegalia dependiente de las cavidades derechas. Signos de hipertensión pulmonar. Derrame pleural bilateral moderado y atelectasia de los lóbulos inferiores. Algunos signos de edema intersticial. Leve derrame pericárdico. Tubo traqueal adyacente a la carina. Sonda enteral en el esófago. Signos de daño hepático crónico. Ascitis.